Informe de TC de tórax
Hallazgos: Árbol traqueobronquial principal permeable. No se observan focos de condensación ni nódulos pulmonares sospechosos. Superficie pleural sin alteraciones. Corazón de tamaño normal. No se observa derrame pericárdico. Grandes vasos mediastínicos de calibre y trayecto normales. No se observan linfonodos mediastínicos aumentados de tamaño. Esqueleto torácico sin lesiones traumáticas ni infiltrativas evidentes. Nódulos tiroideos bilaterales de hasta 14 mm
Impresión: Nódulos tiroideos